TC de tórax
Descripción de hallazgos: Árbol traqueo-bronquial principal permeable. Severo derrame pleural derecho con densidad líquida y con leve cantidad en porciones anti declives, que determina desplazamiento del mediastino hacia contralateral, hallazgos no presentes en estudio previo. Atelectasia completa del lóbulo inferior derecho y parcial del lóbulo medio y lóbulo superior derecho, los que presentan focos de condensación peribroncovasculares. Finas bandas atelectásicas en la língula. Corazón de tamaño normal. No se observa derrame pericárdico. Grandes vasos mediastínicos de trayecto y calibre normales. No se observan linfonodos mediastínicos aumentados de tamaño. Esqueleto torácico sin lesiones de aspecto agresivo. En las porciones visibles del abdomen se identifica menor tamaño y grosor parenquimatoso renal izquierdo, moderada - severa hidronefrosis derecha asociada a edema perirrenal, nefrolitiasis izquierda y posible nefrolitiasis derecha, parcialmente visualizada.
Impresión: Severo derrame pleural derecho, que determina desplazamiento del mediastino hacia contralateral, con algunos signos que sugieren loculación. Atelectasia completa del LID y atelectasias parciales con condensaciones peribroncovasculares del LM y LSD, patrón atípico para COVID. Severa hidronefrosis derecha y edema perirrenal. Nefrolitiasis bilateral. Nefropatía crónica izquierda.